Hallazgos: Árbol Traqueo-bronquial principal permeable. Bronquiolectasias en ápices pulmonares. No se identifican imágenes de condensación ni nódulos pulmonares sospechosos. Opacidad nodular poligonal en segmento superior del lóbulo inferior izquierdo, con el aspecto de un linfonodo intrapulmonar. Banda atelectásica basal izquierda. En particular no se identifican signos sugerentes de enfermedad pulmonar intersticial difusa. Corazón de tamaño normal. Pericardio fino, sin derrame. No se observa derrame pleural. Grandes vasos mediastínicos de calibre y trayecto conservados. Placas ateromatosas calcificadas en aorta y troncos supraaórticos. No se identifican adenopatías mediastínicas. Esqueleto torácico sin lesiones agresivas evidentes.
Impresión diagnóstica: Examen sin evidencia de enfermedad pulmonar difusa. Ateromatosis aórtica y de vasos supraaórticos.